Hallazgos: Árbol tráqueo-bronquial principal permeable. Grandes vasos mediastínicos de trayecto y calibre normal. La arteria pulmonar mide 24 mm a nivel de la bifurcación. Se observan áreas de opacidad en vidrio esmerilado asociado bronquiectasias por tracción de predominio basal y periférico. Disminución de volumen de lóbulos inferiores. Leve derrame pleural bilateral. A derecha se observa derrame en cisura mayor. No se observa linfonodos mediastínicos aumentados de tamaño. Corazón de tamaño aumentado a expensas de ventrículo izquierdo. Dilatación esofágica hasta un diámetro aproximado de 3.5 cm Placas cálcicas parietales en aorta. Nodulo hepatico hipodenso de 6 mm de diametro, compatible con quiste.
Impresión: Los hallazgos descritos son compatibles con fibrosis pulmonar. Por la ausencia de panal puede corresponder tanto a NSIP fibrosa como UIP. Derrame pleural bilateral. Cardiomegalia. Dilatación esofágica.